TC de tórax
Hallazgos: Leve artefacto de movimiento. Tráquea y bronquios principales permeables, con algunas secreciones en el lumen. Tubo endotraqueal con extremo a 2.5 cm de la carina. Persisten múltiples áreas de compromiso alveolar bilaterales, las que en los lóbulos superiores, lóbulo medio y lóbulo inferior derecho han disminuido de densidad, predominando el vidrio esmerilado, con algunos focos de condensación parcheados. Sin embargo, en el lóbulo inferior izquierdo persiste extensa condensación sin variaciones significativas. No se observa derrame pleural ni neumotórax. Grandes vasos mediastínicos de trayecto y calibre normales. Corazón de tamaño normal. Leve derrame pericárdico. Catéter venoso derecho con extremo en vena cava superior. Sonda enteral con extremo infradiafragmático.
Impresión: Neumonia multifocal con disminución del compromiso pulmonar al comparar con examen previo. Leve derrame pericárdico.